Informe de TC de tórax

Descripción de hallazgos:
Traquea y bronquios principales de calibre normal. Parénquima pulmonar de estructura conservada, sin focos de condensación. Nódulos calcificados en lóbulo medio, sin cambios con examen anterior. Nódulo pulmonar de 4 mm en el segmento basal lateral del lóbulo inferior izquierdo, sin cambios con estudio previo. Grandes vasos mediastínicos de calibre normal. Corazón levemente aumentado de tamaño. No se observan linfonodos mediastínicos mayores a 10 mm. Lesiones líticas en cuerpos vertebrales esternón y escápula, sin cambios. Nódulo tiroideo derecho sin cambios.

Impresión:
Nódulo pulmonar sin cambio con estudio anterior. Lesiones osteolíticas sin cambios. Nódulo tiroideo derecho.